HALLAZGOS:
Tubo traqueal con su extremo distal de 15 mm de la carina. Árbol traqueo-bronquial principal permeable, con engrosamiento de la pared bronquial de los bronquios principales, lóbulo medio, língula y ambos lóbulos inferiores. Imágenes densas apicales derecha, de las cuales presentan calcificaciones en su interior, de aspecto retráctil, asociado a algunas bronquiectasias por tracción, hallazgos de aspecto secuelar. Nódulos calcificados en el parénquima pulmonar, en particular en el lóbulo superior derecho y en língula, que pueden reflejar enfermedad granulomatosa previa. Nódulo sólido de 5 mm y otro de 2 mm en la língula, Atelectasias subsegmentarias bibasales, mayores a izquierda. Atelectasia del lóbulo interior izquierdo No se observan focos de condensación en el parénquima pulmonar. Superficies pleurales y pericardio sin alteraciones. Aumento del tamaño cardiaco. Leve dilatación del tronco de la arteria pulmonar, mide hasta 30 mm. Aorta ascendente de calibre normal. Placas de ateroma calcificadas en el cayado aórtico, vasos supraaórticos y coronarios. No se observan linfonodos mediastínicos aumentados de tamaño. Esqueleto torácico sin lesiones traumáticas ni infiltrativas evidentes.

IMPRESIÓN:
Leve dilatación del tronco de la arteria pulmonar, lo que puede estar en el contexto de hipertensión pulmonar. Aumento del tamaño cardiaco. Ateromatosis aórtica, de vasos supraaorticos y coronaria.